Hallazgos:
Árbol traqueo-bronquial principal permeable. No se observan imágenes de condensación. Nódulo sólido de 5 mm en segmento basal lateral del lóbulo inferior izquierdo (imagen 225), como hallazgo incidental inespecífico. Superficies pleurales y pericardio sin alteraciones. Corazón de tamaño normal. Grandes vasos mediastínicos de trayecto y calibre normales. No se observan linfonodos mediastínicos aumentados de tamaño. Esqueleto torácico sin lesiones agresivas.

Impresión:
Examen sin hallazgos patológicos.